TC de tórax

Hallazgos:
Árbol traqueo-bronquial principal permeable. Se observan pequeños focos perifericos de opacidades en vidrio esmerilado tenue, mal delimitadas en el segmento basal posterior del LID y en LII. Superficies pleurales y pericardio sin alteraciones. Corazón de tamaño normal. Grandes vasos mediastínicos de trayecto y calibre normales. No se observan linfonodos mediastínicos aumentados de tamaño. Tiroides de aspecto normal. Esqueleto torácico sin lesiones traumáticas ni infiltrativas evidentes.

Impresión:
Tenues opacidades en vidrio esmerilado en lóbulos inferiores, de aspecto inflamatorio.